Informe de TC de tórax
Hallazgos: Examen técnicamente adecuado, con buena opacificación de la arteria pulmonar y sus ramas principales.No se observan defectos de llene en el árbol arterial pulmonar compatibles con trombos. Tronco de la arteria pulmonar de 18 mm de diámetro. Cámaras cardiacas de tamaño conservado, con relación VD/VI < 1. Grandes vasos mediastínicos de disposición normal. Tiroides no visualizada, mínimo neumomediastino y moderado enfisema de las partes blandas cervicales anteriores, posiblemente en contexto post quirúrgico reciente. No se observan linfonodos mediastínicos aumentados de tamaño. Superficies pleurales y pericardio sin alteraciones. Árbol traqueo-bronquial principal permeable. Pulmones adecuadamente insuflados, sin imágenes de condensación ni nódulos mayores de 4mm. Esqueleto torácico sin lesiones traumáticas ni infiltrativas evidentes. Nódulo hipodenso de 15mm en el aspecto anterior del riñón izquierdo.
Impresión diagnóstica: Examen sin evidencias de tromboembolismo pulmonar. Cambios de aspecto postquirúrgico. Nódulo renal izquierdo inespecífico.